Informe de TC de tórax

Hallazgos:
Árbol traqueo-bronquial principal permeable. Engrosamiento parietal bronquial leve. No se observan imágenes de condensación. Nódulo sólido poligonal de 8 mm en língula. Banda densa de aspecto cicatricial en língula. Superficies pleurales y pericardio sin alteraciones. Corazón de tamaño normal. Grandes vasos mediastínicos de trayecto y calibre normales. Ateromatosis cálcica de la aorta. No se observan linfonodos mediastínicos aumentados de tamaño. Esqueleto torácico sin lesiones traumáticas ni infiltrativas evidentes.

Impresión:
Patología de la vía aérea caracterizada por leve engrosamiento parietal bronquial. Nódulo sólido en língula, indeterminado. Ateromatosis aórtica.